Informe de TC de tórax

Hallazgos:
Árbol tráqueo-bronquial principal permeable. Aorta ascendente de 39 mm, descendente de 34 mm y arteria pulmonar de 25 mm a nivel de su bifurcación. Se observa una dilatación de 7 cm de aorta descendente, con hematoma y lumen con endoprótesis en similar posición que en examen previo. Tubo pleural ingresando por hemitórax derecho, bien posicionado. Catéter yugular derecho, cuyo extremo distal se ubica en vena cava superior. Pulmones con condensaciones atelectásicas del bibasales. Derrame pleural izquierdo leve. Derrame pleural derecho, de similar cuantía que en examen previo de contenido denso el que impresiona loculado, por presencia de burbujas aéreas escasas en zonas dependientes. No se observan linfonodos mediastínicos aumentados de tamaño. Corazón de tamaño normal. Válvula aórtica con gruesas calcificaciones.

Impresión:
Control de aneurisma de la aorta descendente roto, con endoprótesis aórtica, sin cambios al comparar con examen previo. Derrame pleural derecho loculado y de aspecto hemático.